INFORME DE TC DE TÓRAX

HALLAZGOS:
Tráquea y bronquios principales permeables, con algunas secreciones en el lumen. Leve derrame pleural derecho y laminar izquierdo. Bandas atelectásicas en los lóbulos inferiores y lóbulo superior derecho. No se observa focos de condensación. No se identifica neumotórax. Grandes vasos mediastínicos permeables y de calibre normal. Corazón de tamaño normal. Calcificaciones parietales aórticas, en troncos supraaórticos y en arterias coronarias. No se observaron adenopatías. Alteración difusa de la densidad ósea, compatible con nefropatía crónica. Catéter yugular derecho con extremo distal en vena cava superior. Clip en el aspecto posterior del lóbulo tiroideo izquierdo.

IMPRESIÓN:
Leve derrame pleural derecho y derrame laminar izquierdo. Atelectasias bilaterales. Ateromatosis aortocoronaria.